Tomografía computada de tórax
Descripción de hallazgos: Árbol traqueo-bronquial principal permeable, con divertículo traqueal posterior derecho. Bronquiectasias cilíndricas y quísticas bilaterales de predominio periférico, que comprometen prácticamente todos los segmentos pulmonares, especialmente el lóbulo medio y los lóbulos inferiores, con ocupación del lumen por contenido denso y algunas calcificaciones. Algunas opacidades nodulares centrolobulillares en el lóbulo medio. Áreas de relleno alveolar mal definidas periféricas en lóbulo medio, língula y principalmente en lóbulo inferior derecho. No se identifica nódulos sospechosos. Vasos mediastínicos de trayecto y calibre normales. Corazón de tamaño normal. Linfonodos mediastínicos de hasta 10 mm en la región prevascular derecha. Pequeña hernia hiatal por deslizamiento. Glándula tiroides heterogénea. Acuñamiento del cuerpo vertebral L1.
Impresión: Extensas bronquiectasias bilaterales y signos inflamatorios de la vía aérea. Pequeños focos de relleno alveolar bilaterales. Hernia hiatal. Acuñamiento vertebral lumbar.